TC de tórax

Descripción de hallazgos:
Arbol traqueo bronquial principal permeable. Parénquima pulmonar sin nódulos ni condensaciones. Superficies pleurales y pericardio sin alteraciones. Corazón de tamaño normal. Grandes vasos mediastínicos de calibre y trayectos normales. El tronco de la arteria pulmonar mide 23 mm, sin signos de trombosis en sus ramas pulmonares. Aorta ascendente mide 34 mm y la descendente 28 mm de diámetro respectivamente con placas ateromatosas en su pared. No hay adenopatias mediastinicas. Esqueleto torácico sin alteraciones.

Impresión diagnóstica:
Ateromatosis aórtica.